Hallazgos: Árbol traqueo-bronquial principal permeable. Atelectasias subsegmentarias bibasales. Opacidades reticulares subpleurales, mayor a derecha que podría estar en contexto de hipoinsuflación. No se observa imagen de condensación ni nódulos. Pequeño quiste pulmonar en el segmento anterior de lóbulo superior derecho. No ae observa derrame pleural ni pericárdico. Corazón de tamaño normal. Grandes vasos mediastínicos de trayecto y calibre normales. Ateromatosis parcialmente calcificada en el arco aórtico con extensión hacia sus ramas supraaórticas. Adenopatías mediastínicas paratraqueales y paraórticas de hasta 10 mm. Esqueleto torácico sin lesiones.
Impresión: Adenopatías mediastínicas, de aspecto inespecífico. Atelectasias subsegmentarias bibasales. Pequeña quiste pulmonar. Ateromatosis aórtica y de los vasos supraaórticos.